TC de tórax
Hallazgos: Árbol traqueo-bronquial principal permeable. Pulmones adecuadamente insuflados, sin imágenes de condensación ni nódulos. Engrosamiento pleural focal, en el aspecto posterior del segmento superior del LII, que mide 14 x 3 mm, de aspecto indeterminado. No se observa derrame pleural. Pericardio sin alteraciones. Corazón de tamaño normal. Grandes vasos mediastínicos de trayecto y disposición normales. No se observan linfonodos mediastínicos aumentados de tamaño. No se identifica rasgos de fractura.
Impresión: Pequeño engrosamiento pleural focal en el aspecto posterior del hemitórax izquierdo, de aspecto indeterminado.